TC DE TÓRAX

HALLAZGOS:
Árbol traqueo-bronquial principal permeable. No se observa imágenes de condensación. En el segmento apical del lóbulo superior derecho, se identifica un nódulo sólido subpleural de 7 mm. (Imagen 30). Dos nódulos sólidos de 6 y 3 mm en el segmento anterior del lóbulo superior derecho (imagen 92 y 99 respectivamente) Nódulo sólido subpleural de 6 mm en el segmento lateral del lóbulo medio (Imagen 163) y de 8 mm en el segmento basal lateral del lóbulo inferior derecho. (Imagen 209). Dos nódulos sólidos de forma triangular, uno en el segmento apicoposterior del lóbulo superior izquierdo (Imagen 37) y otro de 4 mm (imagen 53) ambos con aspecto de linfonodos intrapulmoanares. Nódulo de 6 mm en el segmento lingular (imagen 136). Al menos cuatro nódulos pericisurales izquierdos de hasta 9 mm (Imagen 130). Moderado enfisema paraseptal y centrolobulillar, de predominio apical. Opacidades en vidrio esmerilado periférico y de predominio basal, asociado algunas imágenes quísticas en su espesor. Superficie pleural y pericardio sin alteraciones. Corazón de tamaño normal. Calcificación del anillo valvular aórtico y de arterias coronarias. Aorta ascendente aumentada de calibre, mide 50 mm, con placas calcificadas parietales. El cayado aórtico mide 38 mm y la aorta descendente proximal 40 mm. Tronco de la arteria pulmonar levemente dilatado, mide hasta 33 mm. Resto de grandes vasos mediastínicos de calibre y trayecto conservados. No se observa linfonodos mediastínicos aumentados de tamaño. Esqueleto torácico sin lesiones traumáticas ni infiltrativas evidentes.

IMPRESIÓN:
Múltiples nódulos pulmonares bilaterales, de naturaleza indeterminada. Moderado enfisema paraseptal y centrolobulillar. Signos enfermedad pulmonar intersticial relacionada al tabaco. Aneurisma de la aorta torácica. Aumento de calibre del tronco de la arteria pulmonar, hallazgo que puede estar en contexto de hipertensión pulmonar. Ateromatosis aórtica y de vasos coronarios.